Informe de TC de tórax
Hallazgos: Arbol tráqueo bronquial principal permeable, con leve engrosamiento de las paredes bronquiales, sin cambios. No se observa imágenes de condensación. Nódulo pulmonar sólido, en la región central de segmentos basales del lóbulo inferior izquierdo, de 12 mm., sin cambios respectos a estudios previos (imagen 106). No han aparecido otras lesiones nodulares de aspecto sospechoso. No se observa derrame pleural. Pericardio sin alteraciones. Corazón de tamaño normal. Ateromatosis de arterias coronarias. Grandes vasos mediastínicos de calibre y trayecto normales. Calcificaciones parietales aórticas. Catéter central con su extremo distal se insinúa vena cava superior. No se observan linfonodos mediastínicos aumentados de tamaño. Esqueleto torácico sin lesiones óseas de aspecto agresivo.
Impresión diagnóstica: Nódulo pulmonar sólido del lóbulo inferior izquierdo sin cambios significativos respecto a estudio previo. Ateromatosis aórtica y coronaria